Informe de TC de tórax

Hallazgos:
Vía aérea principal permeable. Mínimos cambios cicatriciales en los lóbulos superiores. Tenues opacidades en vidrio esmerilado peribroncovasculares bilaterales, parchadas, que predominan en el segmento medial del lóbulo medio y ambas bases, asociadas a escasos nódulos centrolobulillares bilaterales en ambos lóbulos superiores. No se observa panal ni focos de condensación. Escasas imágenes de enfisema. Nódulo sólido de 5 mm en el segmento superior de la língula (imagen 150). No se observa derrame pleural. Corazón de tamaño normal. Pericardio sin alteraciones. Grandes vasos mediastínicos de trayecto y calibre conservados. Placas de ateroma calcificadas aorticas y coronarias. Múltiples linfonodos mediastínicos de hasta 8 mm de diámetro menor. Esqueleto torácico sin lesiones infiltrativas.

Impresión:
Escasas opacidades en vidrio esmerilado bilaterales, posiblemente inflamatorias. Nódulo pulmonar izquierdo indeterminado. Ateromatosis calcificada aortocoronaria.